Descripción de hallazgos:
En hemitórax izquierdo persiste un importante engrosamiento parietal nodular de aspecto metastásico y adenopatías hiliares mediastínicas bilaterales. Al comparar con examen anterior a aparecido un moderado derrame pleural derecho que se relaciona con la presencia de nódulos pleurales también a este lado. Al correlacionar con la secuencia radiológica han aparecido focos de relleno alveolar en el lóbulo superior derecho, principalmente segmento anterior y apical que son sospechoso de un foco infeccioso. Grandes vasos de calibre conservado. Corazón de tamaño normal.

Impresión diagnóstica:
Metástasis pleurales bilaterales mayor a izquierda. Moderado derrame pleural derecho. Foco de relleno alveolar en el lóbulo superior derecho sospechoso de neumonía.